TOMOGRAFÍA COMPUTADA DE TÓRAX
HALLAZGOS: Contraste adecuado de la arteria pulmonar y sus ramas, no se observaron defectos de llenado que sugieran trombos. El tronco de la arteria pulmonar mide 27 mm. Cámaras cardíacas con dilatación del VI y de la aurícula izquierda. No se observa derrame pericárdico. Aorta torácica permeable y de calibre normal, con placas de ateroma calcificadas parietales. No se observa derrame pleural. Tampoco se observaron adenopatías. Vía aérea principal permeable. Hipoinsuflación. No se observa focos de condensación ni nódulos pulmonares de carácter sospechoso. Catéter central derecho con extremo distal en aurícula derecha. Leve enfisema pulmonar paraseptal. Sin lesiones óseas de carácter agresivo. Riñones poliquísticos. Algunas lesiones focales hepáticas de aspecto quístico.
IMPRESIÓN DIAGNÓSTICA: Sin evidencia de tromboembolismo pulmonar. Ateromatosis aórtica. Dilatación de cámaras cardíacas izquierdas. Leve enfisema pulmonar.